TC de tórax
Descripción de hallazgos: Árbol traqueo-bronquial principal permeable. Pulmones adecuadamente insuflados. Varios nódulos pulmonares bilaterales de distribución aleatoria y de distintos tamaños, el mayor de 5 mm ubicado en segmento superior de la língula (imagen 168), el resto en pulmón izquierdo de menor tamaño (imagen 197, 150, 113). Bandas atelectásicas basales bilaterales. Corazón de tamaño normal. No se observa derrame pleural ni neumotórax. Vasos supraaórticos de configuración normal. Ateromatosis cálcica en aorta, origen de arteria subclavia y origen de tronco arterial braquiocefálico Múltiples adenopatías paratraqueales derechas, en cadena mamaria interna derecha y en grupo subcarinal, estas últimas constituyendo un conglomerado de 51 x 53 x 23 mm. Esqueleto torácico sin lesiones traumáticas ni destructivas.
Impresión diagnóstica: Nódulos pulmonares bilaterales sugerentes de implantes secundarios. Adenopatías mediastínicas, la mayor subcarinal. Ateromatosis aortica y de vasos supraaórticos.